Informe de TC de tórax

Descripción de hallazgos:
Árbol traqueo-bronquial principal permeable. Pulmones sin imágenes de condensación. Nódulo sólido de 8 mm (imagen 164) en segmento superior del lóbulo inferior derecho. Nódulos parcialmente calcificados de 6 y 7 mm en el mismo segmento (imagen 124 y 145). Nódulo de 2 mm en segmento superior del lóbulo inferior izquierdo (imagen 123). Nódulos calcificados de 2 y 9 mm en lóbulo inferior izquierdo y en lóbulo medio, benignos. Engrosamiento pleural apical bilateral con algunas calcificaciones y retracción del parénquima, de aspecto cicatricial. Pericardio sin alteraciones. Corazón de tamaño normal. Calcificaciones de arterias coronarias. Grandes vasos mediastínicos de trayecto y calibre normales. Ateromatosis calcificada aórtica. No se observa linfonodos mediastínicos aumentados de tamaño. Linfonodo calcificado subcarinal. No se observa lesiones óseas traumáticas ni destructivas. Signos de mastectomía izquierda. Signos de daño hepático crónico, con una lesión sólida de 96 mm en su eje mayor, concordante con diagnóstico de referencia.

Impresión:
Nódulos pulmonares de naturaleza indeterminada. Ateromatosis calcificada aórtica y coronaria.